TC de tórax
Hallazgos: Árbol tráqueo bronquial principal permeable. Bronquiectasias cilíndricas bilaterales de predominio basal. Enfisema centrolobulillar y paraseptal moderado, de predominio hacia lóbulos superiores. Nódulo sólido de 5 mm en la língula (imagen 175), en la anterior tomografía este nódulo no era visible dado atelectasia parcial de dicho lóbulo. No se observa focos de condensación. Superficies pleurales y pericárdicas sin alteraciones. Corazón de tamaño normal. Grandes vasos mediastínicos de trayecto conservado. Ateromatosis aorto-coronaria calcificada. Arteria bronquial derecha aumentada de calibre hasta 3 mm. No se observa linfonodos mediastínicos mayores de 10 mm. de diámetro menor. Ha disminuido significativamente de tamaño el tejido con densidad de partes blandas peribroncovascular del hilio derecho, que se extendía al mediastino, persistiendo escaso tejido alrededor de los vasos del lóbulo inferior derecho. Acuñamiento anterior del cuerpo vertebral de L1, sin cambios. Nódulo tiroídeo izquierdo sin cambios. Nódulo con densidad de tejido adiposo en los músculos de la región escapular derecha.
Impresión: Significativa disminución de tamaño del tejido de partes blandas perihiliar y mediastínico a derecha. Enfisema pulmonar moderado. Pequeño nódulo pulmón lingular, de naturaleza indeterminada. Ateromatosis aorto-coronaria. Acuñamiento de L1. Nódulo de estirpe lipomatosa muscular escapular derecho, posiblemente lipoma.